TC de tórax
Hallazgos: Tubo de traqueostomía a 52 mm de la carina. Se han retirado los tubos de pleurostomía. Neumotórax derecho y derrame de mayor cuantía respecto a tomografía previa. Derrame pleural izquierdo loculado de leve mayor cuantía, con componente intracisural sin cambios. Hacia lateral se observa una imagen líquida de mayor densidad que impresiona corresponder a contenido hemático. Neumotórax tabicado en el lado izquierdo, sin cambios significativos. Derrame pleural izquierdo loculado y tabicado, de leve menor cuantía. Corazón de tamaño normal. Derrame pericárdico leve, sin cambios. Neumomediastino residual. Colección mediastínica anterior comunicada con la cavidad pleural derecha. Colecciones pequeñas paraesofágicas y para-aórtica de similar cuantía,. Se ha retirado el catéter venoso izquierdo. Catéter venoso derecho subclavio con extremo distal en tronco braquiocefálico. Ya no presenta enfisema de partes blandas. No se observa colecciones de partes blandas.
Impresión: Empiema bilateral loculado. Hidroneumotórax derecho, mayor cuantía que en el estudio anterior. Colección mediastínica anterior comunicada con la cavidad pleural derecha. Pequeñas colecciones mediastínicas paraesofágica y paraaórticas sin variaciones. Hidroneumotórax izquierdo sin cambios.